Descripción de hallazgos: Compromiso pulmonar difuso caracterizado por densidades reticulares intra lobulillares, bronquiolectasias por tracción y escaso panal, sin gradiente craneo caudal ni predominio en el plano axial. Nódulo sólido de 12 mm de diámetro en el lóbulo inferior derecho (imagen 213). Nódulo sólido ovalado de 25x13x20 mm de diámetro en el segmento anterior del lóbulo superior izquierdo en situación paramediastínica (imagen 121), que aparentemente invade el tejido adiposo mediastínico. Linfonodo mediastínico paratraqueal inferior izquierdo y subcarinal aumentados de tamaño. Dilatación del tronco arteria pulmonar y del ventrículo derecho. Ateromatosis aórtica.
Impresión diagnóstica: Enfermedad pulmonar difusa fibrosante sin caracteres de especificidad. Nódulos pulmonares sólidos, uno de ellos con sospecha de compromiso de tejido adiposo mediastínico. Adenopatías mediastínicas.